TC de tórax

Descripción de hallazgos:
Examen limitado por hipoinsuflación y movimiento respiratorio. Secreciones en tráquea y árbol bronquial derecho con ocupación de algunas ramas segmentarias del lóbulo medio e inferior. Disminución de volumen del campo pulmonar derecho, con atelectasia - condensación del segmento posterior de lóbulo superior derecho, del lóbulo medio y prácticamente total del lóbulo inferior derecho. Persisten las atelectasias parciales del lóbulo inferior izquierdo. Ha aumentado el derrame pleural derecho, el cual en control actual es de cuantía moderada. Similar leve derrame pleural izquierdo. Corazón aumentado de tamaño. Leve derrame pericárdico, que alcanza un grosor de 4 mm. Grandes vasos mediastínicos de calibre conservado. No se observan linfonodos mediastínicos mayores de 10 mm. Algunas adenopatías cervicales inferiores de hasta 11 mm, mayores a izquierda. Adenopatía hiliar derecha descrita en examen previo, no visualizada en este estudio sin contraste. El resto del examen no presenta nuevos hallazgos de relevancia que consignar.

Impresión:
Disminución de volumen con atelectasia del lóbulo medio, lóbulo inferior y segmento posterior de lóbulo superior derecho, no siendo posible descartar un proceso infeccioso subyacente. Considerar uso de contraste en control para mejor caracterización. Aumento de derrame pleural derecho, de moderada cuantía. Derrame pleural izquierdo leve. Leve derrame pericárdico. Adenopatías cervicales.